TC de tórax

Descripción de hallazgos:
Examen limitado por artefacto de movimiento respiratorio, que disminuye la calidad de imagen. Vía aérea principal permeable. Traqueostomía, bien situada. No se observa focos de condensación. Enfisema paraseptal sustancial y centrolobulillar leve. Atelectasia parcial de los lóbulos inferiores. Algunas bronquiolectasias por tracción periféricas bibasales. No se observa derrame pleural ni neumotórax. Tiroides aumentada de tamaño, con pequeños nódulos hipodensos bilaterales. Vasos mediastínicos de calibre conservado, permeables. Corazón de tamaño conservado, no se observa derrame pericárdico. Extensas calcificaciones en arterias coronarias y stent en ambos territorios coronarios. Linfonodo subcarinal aumentado de tamaño, con calcificaciones. Sonda enteral avanzada a abdomen. Catéter yugular derecho con extremo distal en vena cava superior. Sin lesiones óseas de carácter agresivo.

Impresión:
Atelectasia parcial de lóbulos inferiores. Enfisema pulmonar y algunos signos de fibrosis pulmonar. Ateromatosis coronaria. Bocio nodular.